Informe de TC de tórax
Hallazgos: Se logra adecuado contraste a nivel de arteria pulmonar y ramas segmentarias. No se observan defectos de llene sugerentes de trombos. Arteria pulmonar a nivel de la bifurcación de calibre normal, mide 27 mm. Cámaras cardiacas de tamaño normal, sin desviación de septo y con relación VD/VI menor a 1. En la periferia del segmento superior del LID se observa masa bien definida de 64 mm de diámetro mayor, que contacta pleura visceral en aproximadamente 50% de su superficie, impresionando respetar plano graso parietal. Mínimo derrame pleural bilateral, de predominio izquierdo. Linfonodos mediastínicos levemente aumentados de tamaño. Calcificaciones parietales aorticas. Sonda nasoenteral avanzada a abdomen. Nódulo tiroídeo derecho hipodenso, de 12 mm.
Impresión: Examen negativo para tromboembolismo pulmonar. Masa pulmonar derecha. Se sugiere estudio histológico. Leve derrame pleural bilateral. Nódulo tiroideo derecho.